INFORME DE TC DE TÓRAX
HALLAZGOS: Árbol traqueo-bronquial principal permeable. Ha aparecido un nódulo alargado en el bronquio del segmento anterior del lóbulo superior derecho, posiblemente impactación mucosa. Pulmones sin imágenes de condensación ni nódulos mayores de 5 mm. Nódulo sólido de 3 mm en segmento apical de lóbulo superior derecho (imagen 46), sin cambios respecto a estudio previo. No han aparecido nuevos nódulos. Superficies pleurales y pericardio sin alteraciones. Corazón de tamaño normal. Grandes vasos mediastínicos de trayecto y calibre normales. Placa de ateroma calcificada del arco aórtico. No se observa linfonodos mediastínicos aumentados de tamaño. Lesiones escleróticas en plataformas de algunos cuerpos vertebrales, sin cambios, compatible con cambios degenerativos. No se observa lesiones óseas destructivas ni infiltrativas. Reservorio de quimioterapia en plano subcutáneo de región pectoral izquierda, con extremo distal en vena cava superior.
IMPRESIÓN: Pequeño nódulo pulmonar derecho, sin cambios respecto a estudio previo. Ateromatosis aórtica.